TC de tórax

Hallazgos:
Vía aérea principal permeable. Traqueocele posterolateral derecho, no complicado. Ha aparecido un pequeño foco de condensación nodular en la periferia del segmento lateral del lóbulo medio, de centro hipodenso (halo reverso). Pequeña malformación vascular de la periferia de la língula sin cambios. Tenue vidrio esmerilado difuso bilateral de predominio en lóbulos superiores, no evidente en examen previo. No han aparecido nódulos pulmonares de carácter sospechoso. Pequeño nódulo de 3 mm en el segmento medial del lóbulo medio (imagen 134), que no ha variado desde 2017. Ha aparecido líquido pleural laminar a izquierda. Corazón de tamaño normal. No se observa derrame pericárdico. Grandes vasos mediastínicos permeables y de calibre conservado. Ateromatosis aórtica leve. No se observa adenopatías mediastínicas, hiliares ni axilares. Reservorio de quimioterapia subcutáneo pectoral izquierdo, con extremo de catéter insinuado en vena cava superior. Pequeños nódulos hipodensos tiroideos, sin cambios. No se identifica lesiones óseas infiltrativas.

Impresión diagnóstica:
Aparición de vidrio esmerilado bilateral y de pequeño foco de condensación en "halo reverso" en el lóbulo medio, pudieran ser de origen inflamatorio. En los diagnósticos diferenciales considerar toxicidad por drogas (neumonía organizada). Derrame pleural laminar izquierdo. Resto del estudio sin variaciones significativas.